TC de tórax
Hallazgos: Árbol traqueo-bronquial principal permeable, con disminución del volumen del pulmón derecho. Leve engrosamiento bronquial asociada a algunas secreciones en bronquios principales e impactaciones mucosas periféricas. Extensas bronquiectasias cilíndricas y principalmente quísticas en el segmento anterior del LSD, en el lóbulo medio y en los segmentos posteriores de ambos lóbulos inferiores, con áreas de vidrio esmerilado de mayor cuantía y más confluente en los segmentos anterior del LSD, posterior del LID y en el LM, asociado a nódulillos centro lobulillares ipsilaterales. Leve enfisema paraseptal y centro lobulillar. Nódulos sólidos bilaterales el de mayor tamaño en el lóbulo inferior izquierdo de 6 mm (imagen 206), ya presente en estudio previo. Los restantes menores de 4 mm, inespecíficos. Superficies pleurales y pericardio sin alteraciones. Corazón de tamaño normal. Placas calcificadas en arterias coronarias. Aorta elongada y tortuosa, con extensas placas ateromatosas mixtas. A nivel toraco abdominal la aorta mide 32 mm, con una placa periférica que disminuye su lumen en aproximadamente un 40% Adenopatías hiliares y mediastínicas, la de mayor tamaño paratraqueal inferior derecha de 19 mm, algunas de ellas con centro hipodenso, de similar tamaño respecto a estudio previo. Esqueleto torácico sin infiltrativas evidentes. Bazo de forma normal con una lesión hipovascular segmentaria en su aspecto anterior en forma de cuña. Pequeñas lesiones renales izquierdas corticales hipovasculares menores de 5 mm y ua lesión con densidad grasa de 22 mm en el polo superior. Aumento de tamaño de ambas glándulas suprarrenales.
Impresión: Extensas bronquiectasias de aspecto secuelar en ambos campos pulmonares, con aumento del vidrio esmerilado y aparición de nodulillos centrolobulillares en el pulmón derecho que puede estar en contexto de sobreinfección. Correlacionar con antecedentes clínicos y controlar. Enfisema pulmonar leve. Adenopatías hiliares y mediastínicas, algunas de ellas con centro necrótico, de similar tamaño. Ateromatosis aortocoronaria. Infarto esplénico segmentario. Lesiones renales izquierdas que se sugieren caracterizar dirigidamente.